Informe de TC de tórax
Descripción de hallazgos: Árbol traqueo-bronquial principal permeable. No identifico imágenes de condensación. Nódulo subsólido de 4 mm en el segmento basal posterior de lóbulo inferior izquierdo, ya presente estudio previo, sin cambios significativos. No se observa otros nódulos. Bandas atelectásicas en segmento anterior de lóbulo superior derecho. Superficies pleurales y pericardio sin alteraciones. Corazón de tamaño normal. Vasos mediastínicos de calibre y trayecto conservados. Placas calcificadas en el arco aórtico, vasos supraaórticos y arterias coronarias. No se identifica linfonodos mediastínicos aumentados de tamaño. Esqueleto torácico sin lesiones óseas traumáticas ni destructivas evidentes. Pequeño nódulo con densidad de tejido adiposo en el músculo subescapular derecho, de 24 mm, posiblemente lipoma. Calcificación puntiforme en el tejido adiposo subcutáneo de la región dorsal, inespecífica.
Impresión: Sin evidencias de diseminación secundaria. Ateromatosis aortocoronaria.